TC de tórax
Hallazgos: Aorta torácica de calibre normal, con acentuada calcificación e irregularidad de la pared en el arco y segmento descendente, con algunas placas ulceradas Severa calcificación de los 3 vasos coronarios. Traquea y bronquios principales permeables. Atelectasia parcial de ambos lóbulos inferiores. Imágenes de engrosamiento en septos interlobulillares en ambas bases pulmonares. Dilatación difusa del esófago torácico, con nivel hidroaéreo. No observo derrame pleural ni derrame pericárdico. No observo adenopatías mediastínicas. En este examen no se visualiza imagen de tromboembolismo pulmonar. Resto sin variación significativa.
Impresión: Extensa ateromatosis aorto-coronaria. Dilatación del esófago, sugerente de un trastorno motor esofágico. Condensación y atelectasia parcial de lóbulos inferiores sin variación.